Informe de TC de tórax
Antecedentes: Sarcoma. Metástasis pulmonares. No se cuenta con estudios previos para comparar.
Hallazgos: Tráquea y bronquios permeables. Lobectomía superior derecha. Nódulos pulmonares bilaterales de hasta 19 mm de diámetro compatibles con lesiones secundarias. Algunos nódulos se han cavitado. En el lóbulo superior izquierdo se observa un nódulo con componente endobronquial de 21 mm. En el lóbulo inferior izquierdo, contactando la superficie mediastínica se observa una masa de 6,6 x 5,3 cm, que desplaza las estructuras adyacentes. No se observa derrame pleural. Aorta torácica y arteria pulmonar de calibre conservado. Corazón de tamaño normal. No se observan adenopatías mediastínicas o hiliares. Vía venosa con extremo en tronco braquiocefálico izquierdo. Hiperplasia tímica. Estructura ósea sin lesiones.
Impresión: Nódulos pulmonares y masa pulmonar izquierda compatibles con metástasis. Lobectomía superior derecha. Hiperplasia tímica.